Informe de TC de tórax

Hallazgos:
Aorta torácica de calibre y trayecto conservados en todos sus segmentos. Origen común del tronco BC derecho y ACC izquierda como variante. Tronco de la arteria pulmonar de 23 mm de diámetro, con buena opacificación de éste y sus ramas. No se identifican defectos de llenado sugerentes de trombos. Dilatación del VI con adelgazamiento miocárdico septoapical y anterior. Calcificaciones coronarias y en plano valvular mitral. Stent en la DA. No se identifican defectos de llenado intracavitarios. Moderado derrame pericárdico. Leve derrame pleural bilateral, mayor a izquierda, sin signos de loculación. No se observa linfonodos mediastínicos aumentados de tamaño. Árbol traqueo-bronquial principal permeable. Atelectasias segmentarias en lóbulos inferiores. No se identifican imágenes de condensación ni nódulos sospechosos. Esqueleto torácico sin lesiones de aspecto agresivo. Cálculo de 4 mm en la vesícula biliar.

Impresión:
Sin evidencia de trombos intracavitarios ni tromboembolismo pulmonar. Adelgazamiento miocárdico y dilatación del VI sugerente de secuela de infarto. Ateromatosis coronaria. Degeneración cálcica valvular mitral. Moderado derrame pericárdico. Leve derrame pleural bilateral. Colecistolitiasis.